DESCRIPCIÓN DE HALLAZGOS: Árbol traqueo-bronquial principal permeable. Leve engrosamiento de paredes bronquiales y bronquiolares, con dilatación bronquial en el LM, língula e impactaciones mucosas. Numerosas opacidades agrupadas redondeadas centrilobulillares en el segmento posterior del LSD de aspecto inflamatorio. Opacidades focales en vidrio esmerilado en ambos pulmonares de hasta 11 mm Opacidades lineales retractiles en segmento basal posterior derecho, lóbulo medio y língula, con dilatación bronquial focal, de aspecto cicatricial. Superficie pleural y pericardio sin alteraciones. Corazón de tamaño normal. Grandes vasos mediastínicos de calibre y trayecto normales. Placas de calcio en leve en la pared aórtica. Linfonodo hiliar derecho levemente aumentado de tamaño, aislado. Espondilosis dorsal.
IMPRESIÓN DIAGNÓSTICA: Signos inflamatorios bronquiales y de bronquiolitis infecciosa en el LSD. Opacidades focales nodulares con atenuación en vidrio esmerilado, posiblemente inflamatorias. Se sugiere controlar.